TC de tórax

Antecedentes clínicos:
Masa axilar izquierda.

Hallazgos:
Tráquea y bronquios permeables. No se observan focos de condensación o nódulos sospechosos. Superficies pleurales normales. Aorta torácica y arteria pulmonar de calibre conservado. Corazón de tamaño normal. Linfonodos hiliares y mediastínicos sin alteraciones. Leve derrame pericárdico, sin evidencia de engrosamiento. Conglomerado de adenopatías en la región axilar izquierda que en conjunto conforman una masa de 6 x 4,9 cm en el plano axial. Se asocia a otras adenopatías de menor tamaño axilares y retropectorales, de hasta 40 mm en el eje mayor. Estructura ósea sin lesiones.

Impresión:
Conglomerado de adenopatías en la región axilar izquierda de aspecto neoplásico. Indispensable estudio histológico. Leve derrame pericárdico.